INFORME DE TC DE TÓRAX

HALLAZGOS:
Tráquea y bronquios principales permeables. Aorta y tronco arteria anterior normal . Escasas placas calcificadas en las paredes aórticas. Corazón de tamaño normal. Pericardio fino. Finas calcificaciones en territorio de arteria coronaria DA. Moderada dilatación del esófago con contenido en su lumen. Acentuado ascenso de la cúpula frénica izquierda provocando atelectasia compresiva del parénquima pulmonar adyacente y desplazamiento de estructuras hiliares ipsilaterales y mediastínicas. No se observa linfonodos mediastínicos aumentados de tamaño. Patrón de atenuación en mosaico en ambos pulmones. Los cortes en espiración muestran áreas de atrapamiento aéreo.

IMPRESIÓN DIAGNÓSTICA:
Ascenso de la cúpula diafragmática izquierda compatible con parálisis frénica. Atelectasia compresiva del parénquima pulmonar de la base pulmonar izquierda. Patrón de atenuación en mosaico con signos de atrapamiento aéreo. Ateromatosis aórtica y coronaria.